TC de tórax

Hallazgos:
Vía aérea principal permeable. Tenues opacidades en vidrio esmerilado parchadas centrolobulillares en el segmento posterior del lóbulo superior derecho. Atelectasias subsegmentarias en el lóbulo medio y língula. No se observa focos de condensación ni nódulos pulmonares mayores de 4 mm. Superficies pleurales sin alteraciones. No se observa derrame pleural. Corazón de tamaño normal. Pericardio normal. Grandes vasos mediastínicos de trayecto y calibre normales. No se observa linfonodos mediastínicos, axilares ni supraclaviculares aumentados de tamaño. Esqueleto torácico sin lesiones infiltrativas evidentes. Pequeña hernia diafragmática posterior derecha sin cambios significativos.

Impresión diagnóstica:
Examen sin evidencia de diseminación torácica de primario conocido.